Tomografía computada de tórax
Hallazgos: Examen técnicamente adecuado, con buena opacificación de la arteria pulmonar y sus ramas. No se observan defectos de llene en el árbol arterial pulmonar compatibles con trombos. Tronco de la arteria pulmonar de 27 mm de diámetro. Cardiomegalia, con relación VD/VI < 1. Engrosamiento del septo interventricular de hasta 17 mm de espesor. Grandes vasos mediastínicos sin alteraciones. No se observan linfonodos mediastínicos aumentados de tamaño. Superficies pleurales y pericardio sin alteraciones. Árbol traqueo-bronquial principal permeable. Opacidades en vidrio esmerilado de distribución periférica y peribroncovascular, que comprometen todos los lóbulos pulmonares, alguna de ellas condensantes en el lóbulo medio y lóbulo inferior izquierdo. Bandas parenquimatosas subpleurales de predominio en los lóbulos inferiores. Quiste aéreo en el segmento superior del lóbulo inferior derecho. Espondilosis dorsal. Esqueleto torácico sin lesiones traumáticas ni de aspecto agresivo. Tiroides aumentada tamaño. Disminución de la densidad hepática en forma difusa y nódulo suprarrenal izquierdo de 10 mm.
Impresión diagnóstica: Examen sin evidencias de tromboembolismo pulmonar. Hallazgos altamente sugerente de neumonía por COVID-19. Cardiomegalia con hipertrofia ventricular izquierda. Bocio. Esteatosis hepática.